Informe de TC de tórax

Antecedentes clínicos de Tu testicular en etapificación. Hallazgos. Tráquea y bronquios de calibre normal, permeables. Nódulos de 3 y 2 mm en segmento apical de lóbulo superior derecho y de 2 mm en segmento basal lateral del lóbulo inferior ipsilateral en relación a estructuras vasculares. No se identifican otras lesiones nodulares pulmonares ni áreas de condensación. No hay evidencias de derrame pleural. Corazón de tamaño y configuración normales. Arteria pulmonar de calibre normal. Aorta de calibre y trayecto normales. Vena cava superior y troncos vasculares sin alteraciones. Adenopatías retrocrural de hasta 7 mm. Nódulo periesofágico de 7mm izquierdo que probablemente corresponda a adenopatía No se identifican adenopatías en mediastino categóricas ni axilares. Pared tórax conservada. No se identifican lesiones óseas destructivas.

Impresión:
Control de Tu testicular en etapificación. Adenopatías retrocrurales. Pequeños nódulos pulmonares sospechosos de lesiones secundarias.